Hallazgos:
Árbol traqueo-bronquial principal permeable. Pulmones adecuadamente insuflados, sin imágenes de condensación. Pequeña opacidad nodular subcisural de 5 mm en segmento basal anterior del lóbulo inferior derecho (imagen 198). Dos nódulos en vidrio esmerilado pulmonares izquierdos de 6 mm, uno en el segmento apicoposterior del lóbulo superior (imagen 84) y otro en el segmento basal lateral del lóbulo inferior (imagen 182). Nódulo sólido de 4 mm en el segmento basal anteromedial del lóbulo inferior izquierdo (imagen 244). Superficies pleurales y pericardio sin alteraciones. Corazón de tamaño normal. Grandes vasos mediastínicos de trayecto y calibre normales. No se observa linfonodos mediastínicos aumentados de tamaño. Esqueleto torácico sin lesiones infiltrativas. Fractura costal del 6° arco izquierdo con signos de consolidación en evolución.

Impresión diagnóstica:
Fractura costal izquierda. Pequeños nódulos pulmonares bilaterales, que pueden ser de origen inflamatorio, de estimarse necesario, se sugiere controlar en 3 meses.